Hallazgos: Adecuado contraste de arteria pulmonar y ramas principales. Dilatación y defectos de llene centrales en ambas ramas arteriales pulmonares principales, que se extienden a ramas lobares, segmentarias y algunas subsegmentarias, compatibles con trombos. Tronco de la arteria pulmonar de calibre normal, mide 29 mm. Corazón de tamaño conservado, con una relación VD - VI menor a 1. Aorta torácica de calibre conservado. Linfonodos mediastínicos de tamaño normal. Vía aérea principal permeable. Pequeños focos de relleno alveolar de base pleural y densidad heterogénea en segmento lingular inferior y segmento basal anterior del lóbulo inferior derecho. Fenómenos atelectásicos en lóbulos inferiores y lóbulo medio. Derrame pleural laminar izquierdo. No se observa neumotórax. Pequeñas hernia hiatal por deslizamiento y hernias diafragmáticas posteriores con contenido adiposo.
Impresión diagnóstica: Tromboembolía pulmonar central bilateral, sin signos de sobrecarga ventricular derecha. Focos de relleno alveolar bilaterales periféricos, que pudieran corresponder a áreas de infarto - hemorragia pulmonar. Derrame pleural laminar izquierdo.